INFORME DE TC DE TÓRAX

HALLAZGOS:
Árbol tráqueo-bronquial principal permeable. Grandes vasos mediastínicos de trayecto y calibre normal. Discreto aumento de tamaño de la colección liquida periprotesica (aorta ascendente). Extenso enfisema paraseptal y centrolobulillar bilateral. Finas bandas atelectásicas basales bilaterales. No se observa derrame pleural ni neumotórax. Corazón aumentado de tamaño. Válvula protésica aórtica y recambio aorta ascendente. Extensas placas de ateroma calcificadas en arco y aorta descendente. Asas de alambre de estereotomía continuas.

IMPRESIÓN DIAGNÓSTICA:
Enfisema buloso. Discreto aumento de la colección periprotésica. Finas bandas atelectásicas bibasales. Ateromatosis calcica aortica.